Informe de TC de tórax
Descripción de hallazgos: Árbol tráqueo-bronquial principal permeable. Pulmones bien insuflados, sin claros focos de condensación. Opacidades lineales planas izquierdas, lineales, no nodulares en el segmento basal superior paracisural y en el segmento basal posterior. Pequeña banda atelectásica lingular a izquierda. No se observa derrame pleural ni neumotórax. Vasos mediastínicos de configuración habitual, con algunas calcificaciones aórticas ateromatosas. No se identifica linfonodos aumentados de tamaño, mediastínicos. Tamaño cardíaco normal. Incidentalmente se identifica lesión de aspecto quístico renal izquierda de 43 mm de diámetro mayor.
Impresión: Opacidades lineales planas, probablemente secuelares. Banda atelectásica lingular. Ateromatosis aórtica. Lesión de aspecto quístico renal izquierda.